TOMOGRAFÍA COMPUTADA DE TÓRAX

DESCRIPCIÓN DE HALLAZGOS:
Árbol tráqueo-bronquial principal permeable. Grandes vasos mediastínicos de trayecto y calibre normal. Aorta con calcificaciones parietales Pulmones bien insuflados, sin sombras de condensación. Nódulo de 3mm en vidrio esmerilado en segmento apicoposterior del LSI Quiste de 11mm en segmento anterior del LSD, de paredes finas No se observa derrame pleural. No se observa linfonodos mediastínicos aumentados de tamaño. Corazón de tamaño normal. Estructura ósea sin alteraciones Esofago dilatado.

IMPRESIÓN DIAGNÓSTICA:
Nódulo en segmento apicoposterior de LSI, de naturaleza indeterminada. Quiste en segmento anterior de LSD. No se observa signos de enfermedad pulmonar difusa. Dilatación del esófago, posiblemente en relación a su enfermedad de base.